Informe de TC de tórax
Antecedentes clínicos: Cáncer de colon etapa II operado. Se compara con estudio previo de septiembre de 2017. HALAZGOS: Árbol traqueo-bronquial principal permeable. No se observan imágenes de condensación ni nódulos sospechosos. Superficies pleurales y pericardio sin alteraciones. Corazón de tamaño normal. Grandes vasos mediastínicos de trayecto y calibre normales. No se observan linfonodos mediastínicos ni axilares mayores de 10 mm. Leve aumento de tamaño de la glándula tiroides. Esqueleto torácico sin lesiones traumáticas ni infiltrativas evidentes. Reservorio de quimioterapia, con extremo distal del catéter en aurícula derecha.
Impresión: Examen sin hallazgos sugerentes de diseminación torácica. Bocio leve.